HALLAZGOS:
Árbol tráqueo-bronquial principal permeable. Grandes vasos mediastínicos de trayecto y calibre normal, con placas calcicas parietales en arco aórtico. Infiltrados reticulares intralobulillares bilaterales, de distribución periférica con predominio basal asociadas a bronquiolectasias de tracción, con leve aumento del reticulado al comparar con examen previo. No se observan imágenes evidentes de condensación. Opacidad nodular de 3 mm en el segmento apical del LSD, sin variaciones La imagen redondeada en mediastino anterior, descrita previamente, mide en este control 22 x 20 mm. No se observan linfonodos mediastínicos mayores de 10 mm de diámetro. Corazón de tamaño normal, con algunas calcificaciones en arterias coronarias.

IMPRESIÓN:
Enfermedad pulmonar difusa con signos de progresión. Nódulo del mediastino anterior, sin variación significativa en comparación a examen previo.